Hallazgos: Árbol tráqueo-bronquial principal permeable. Grandes vasos mediastínicos de trayecto y calibre normal. Ateromatosis cálcica aórtica. Aorta ascendente de 28 mm, descendente de 24 mm y tronco de la arteria pulmonar de 22 mm. Pulmones bien insuflados, sin imágenes de condensación. Atelectasias planas bibasales. Nódulo calcificado menores de 2mm en segmento basal anterior y basal lateral del lóbulo inferior derecho. No se observa derrame pleural. No se observa linfonodos mediastínicos aumentados de tamaño. Corazón de tamaño normal. Esqueleto toráxico sin lesiones. Nódulo tiroideo derecho de 10mm
Impresión: Nódulos calcificados de naturaleza benigna.